TC de tórax
Hallazgos: Árbol tráqueo-bronquial principal permeable. Pequeño traqueocele superior derecho. Deformidad de la traquea subglotica. Grandes vasos mediastínicos de trayecto y calibre normales. Pulmones bien insuflados. Múltiples focos nodulares de relleno alveolar, que, respecto a examen previo, son de menor tamaño y menor densidad. Bronquiectasias de lóbulos superiores, asociadas a cambios fibróticos, mayor a izquierda, sin cambios. No se observa derrame pleural. Linfonodo subcarinal sin cambios. Corazón de tamaño normal.
Impresión: Imágenes de relleno alveolar nodular multifocal, de menor tamaño que en estudio previo. Resto del estudio sin variaciones significativas.